TC de tórax
Antecedentes: Tos crónica, sospecha de bronquiectasias. No se cuenta con exámenes previos.
Hallazgos: Vía aérea principal permeable, con secreciones en el lumen de la tráquea y fenómenos de impactación mucosa en la vía aérea distal. Engrosamiento difuso de las paredes bronquiales. Pequeñas bronquiectasias y bronquiolectasias cilíndricas en el segmento anterior del lóbulo superior derecho, asociadas a pequeñas imágenes de relleno alveolar en la periferia. Muy tenue vidrio esmerilado peribroncovascular en el lóbulo superior izquierdo. Atelectasias subsegmentarias en língula, lóbulo medio y lóbulos inferiores, No se observa nódulos pulmonares sospechosos ni derrame pleural. Nódulo densamente calcificado en el segmento basal anterior del lóbulo inferior derecho, benigno. Grandes vasos mediastínicos de calibre conservado. Placas de ateroma calcificadas aórticas y en troncos supraaórticos. Corazón levemente aumentado de tamaño, a expensas de las aurículas. Extensas calcificaciones en arterias coronarias. No se observa derrame pericárdico. No se observa adenopatías mediastínicas. No se identifica lesiones óseas destructivas en el esqueleto torácico. Calcificaciones vasculares en ambas regiones pectorales. Nódulo renal derecho hiperdenso en el polo superior, de 12 mm.
Impresión: Bronquiectasias y bronquiolectasias en lóbulo superior derecho y signos inflamatorios bronquiales bilaterales. Ateromatosis aortocoronaria. Nódulo renal derecho, de naturaleza indeterminada, pudiera corresponder a quiste con contenido denso.